TC de tórax
Hallazgos: Vía aérea principal permeable. No se observa focos de condensación. Nódulo pulmonar sólido de 12 mm en el segmento apical del lóbulo superior derecho, con algunas calcificaciones y pequeñas zonas puntiformes de baja densidad. Pequeño nódulo calcificado de 2 mm en el segmento superior del lóbulo inferior izquierdo, benigno. No se observa derrame pleural. Grandes vasos mediastínicos de calibre y trayecto conservados. Placas de ateroma parietales calcificadas aórticas y en troncos supraaórticos, con compromiso de la raíz aórtica, y en mayor medida, del arco aórtico. Corazón de tamaño normal. Extensas calcificaciones en arterias coronarias. Linfonodos mediastínicos menores de 10 mm. Pequeñas hernias diafragmáticas posteriores bilaterales, con contenido adiposo.
Impresión diagnóstica: Nódulo sólido pulmonar derecho de naturaleza indeterminada, que pudiera corresponder a un hamartoma. Ateromatosis cálcica aórtica, de troncos supraaórticos y de arterias coronarias, según lo descrito.